Tomografía computada de tórax

Descripción de hallazgos:
Tronco de la arteria pulmonar de calibre conservado. No se observa defecto de llene sugerente de trombo. Cámaras cardiacas de tamaño normal. Árbol tráqueo-bronquial principal permeable. Grandes vasos mediastínicos de trayecto y calibre normal. Pulmones bien insuflados, sin sombras de condensación ni nódulos. No se observa derrame pleural. No se observa linfonodos mediastínicos aumentados de tamaño.

Impresión:
Examen negativo para TEP.